Tomografía computada de tórax
Descripción de hallazgos: Examen técnicamente adecuado, con buena opacificación de la arteria pulmonar y sus ramas. No se observa defectos de llene en el árbol arterial pulmonar compatibles con trombos. Tronco de la arteria pulmonar de 29 mm de diámetro. Cámaras cardiacas de tamaño conservado, con relación VD/VI < 1. Restantes vasos mediastínicos sin alteraciones. Placas de ateroma aórticas, algunas parcialmente calcificadas, algunas en troncos supraaórticos. No se observa linfonodos mediastínicos aumentados de tamaño. Derrame pericárdico leve. Árbol traqueo-bronquial principal permeable. Secreciones en el lumen de la tráquea. Derrame pleural leve a izquierda y atelectasias bilaterales de predominio izquierdo. Opacidades nodulares alargada de bordes irregulares con retracción pleuroparenquimatosa adyacente, parcialmente calcificadas de hasta 19 mm apicales en el LSI, con nódulos calcificados en el mismo lóbulo. Otra opacidad nodular peribroncovascular periférica no calcificada de 15 mm en el segmento apical del LSD. Enfisema pulmonar de predominio centrolobulillar moderado. No se observa imágenes de condensación. Cambios degenerativos de la columna dorsal, sin lesiones óseas traumáticas ni infiltrativas. Catéter venoso central yugular derecho, con extremo distal en vena cava superior. Glándula tiroides heterogénea.
Impresión: Examen sin evidencias de tromboembolismo pulmonar. Derrame pleural leve a izquierda. Derrame pericárdico leve. Opacidad nodular del lóbulo superior derecho, que puede ser de origen inflamatorio. Cambios de aspecto crónico en lóbulo superior izquierdo. Ateromatosis aórtica. Enfisema pulmonar moderado.